Hallazgos: Vía aérea principal permeable. No se observan focos de condensación ni nódulos sospechosos. Bandas parenquimatosas arciformes subpleurales bilaterales, sin cambios Opacidades en vidrio esmerilado de los lóbulos superiores, sin cambios. Enfisema paraseptal leve. No se observa derrame pleural. Corazón de tamaño normal. Calcificaciones de las arterias coronarias. No se observa derrame pericárdico. Falta de representación de la vena yugular izquierda y de la vena braquiocefálica ipsilateral. Aorta y tronco pulmonar de calibre conservado. Placas de ateroma hipondensas de la aorta. Ascenso gástrico extrapleural posterolateral derecho, con anastomosis esofagogástrica permeable, sin nódulos ni colecciones adyacentes. No se observan linfonodos aumentados de tamaño.
Impresión diagnóstica: Estudio sin evidencia de diseminación torácica del primario conocido. Resto sin cambios.